TC de tórax

Hallazgos:
Examen con artefacto de movimiento principalmente en ambas bases pulmonares lo que limita su interpretación. Árbol tráqueo-bronquial principal permeable. Disminución del patrón en vidrio esmerilado y focos de condensación descritos en relación a los lóbulos superiores, y aumento de un foco de condensación en el segmento ápico-posterior del LSI, periférico y peribroncovascular. Opacidades reticulares interlobulillares e intralobulillares asociadas a bronquiolectasias y bronquiectasias por tracción, de distribución principalmente periférica y peribroncovasculares, con algún grado de respeto del parénquima subpleural y sin gradiente ápico-basal significativo. Corazón aumentado de tamaño. Placas ateromatosas calcificadas de arteria coronaria izquierda y calcificaciones de la válvula aórtica. Grandes vasos mediastínicos de calibre y trayecto conservado. Ateromas calcificados de la pared aórtica y tronco braquiocefálico. Adenopatía paratraqueal inferior derecha de 12 mm parcialmente calcificada y algunos linfonodos calcificados hiliares derechos. Fracturas de aspecto antiguo de arcos costales anteriores bilaterales.

Impresión diagnóstica:
Disminución del vidrio esmerilado y focos de relleno alveolar descritos en el examen previo. Persistencia de un foco de relleno alveolar en lóbulo superior izquierdo que puede corresponder a foco de neumonía organizada. Enfermedad pulmonar intersticial difusa, con elementos de fibrosis, que puede estar en contexto de su patología de base. Se sugiere controlar. Leve cardiomegalia. Ateromatosis aórtica de vasos supraaórticos y arteria coronaria izquierda.